TC de tórax
Hallazgos: Vía aérea principal permeable. Han aparecido algunas áreas de densidad en vidrio esmerilado peribroncovasculares bilaterales, algunas de ellas nodulares y con componente sólido, la mayoría no visibles en estudio previo, salvo las de los lóbulos superiores. Bandas parenquimatosas densas en los lóbulos inferiores de aspecto cicatricial. Leve engrosamiento septal basal anterior y lateral en el lóbulo inferior derecho y en el lóbulo medio. Leve derrame pleural bilateral. Grandes vasos mediastínicos de calibre conservado, con algunas calcificaciones parietales aórticas. Corazón de tamaño aumentado, con crecimiento del ventrículo izquierdo. Leve cantidad de líquido pericárdico. Linfonodos axilares, supraclaviculares, mediastínicos paratraqueales superiores e inferiores derechos, bilaterales, aumentados de tamaño hasta 15 mm en la región axilar derecha. Derrame pleural bilateral laminar, con pequeño loculo paravertebral derecho. Imágenes escleróticas en arcos costales derechos, inespecíficas. Catéter reservorio en pared torácica anterior izquierda con extremo en vena innominada.
Impresión: Opacidades pulmonares en vidrio esmerilado que pudieran estar en el contexto de infección por hongos. Leve compromiso intersticial pulmonar derecho, inespecífico. Derrame pleural bilateral leve. Adenopatías supraclaviculares, axilares y mediastínicas bilaterales. Dilatación del ventrículo izquierdo. Derrame pleural bilateral leve con pequeño loculo paravertebral derecho.